Informe de TC de tórax

Descripción de hallazgos:
Vía aérea central permeable. No se observan focos de condensación ni nódulos pulmonares sospechosos. Superficies pleurales y pericardio sin alteraciones. Corazón de tamaño normal. Grandes vasos mediastínicos de trayecto y calibre normales. No se observa linfonodos mediastínicos ni hiliares aumentados de tamaño. Reservorio de quimioterapia en región pectoral derecha con extremo distal del catéter en unión cavo atrial. Pequeña hernia hiatal por deslizamiento. Pequeño nódulo tiroideo izquierdo hipodenso de 4 mm, sin cambios. No se observa lesiones óseas agresivas en esqueleto torácico.

Impresión diagnóstica:
Estudio sin evidencia de diseminación torácica. Pequeño nódulo tiroideo izquierdo, sin cambios.